TC de tórax

Hallazgos:
Examen limitado por artefacto de movimiento Árbol tráqueo-bronquial principal permeable. Engrosamiento de paredes de traquea y bronquios principales. Foco de condensación en segmentos basal anterior y lateral de LID. Otros pequeños focos de relleno alveolar segmentos basal posterior y lateral de LII. Grandes vasos mediastínicos de trayecto y calibre normal. No se observa linfonodos mediastínicos aumentados de tamaño. Corazón de tamaño normal. Incidentalmente se observa contenido denso vesicular en su porción dependiente.

Impresión diagnóstica:
Los hallazgos descritos en el parénquima pulmonar son compatibles neumonia multifocal. Se sugiere controlar. Contenido denso vesicular que puede corresponder a microlitiasis.